Hallazgos: Árbol traqueo-bronquial principal permeable. No se observa imágenes de condensación ni nódulos sospechosos. Patrón reticular, asociado a panalización y bronquiectasias por tracción con distribución periférica y gradiente apicobasal, que ha aumentado levemente en relación a estudio previo. Leve enfisema centrolobulillar y paraseptal de predominio en los lóbulos superiores. Superficies pleurales y pericardio sin alteraciones. Corazón de tamaño normal. Grandes vasos mediastínicos de trayecto y calibre normales. Ateromatosis cálcica aórtica, de vasos supraaórticos y de arterias coronarias. No se observa linfonodos mediastínicos ni axilares aumentados de tamaño. Esqueleto torácico sin lesiones traumáticas ni infiltrativas evidentes. Hernia diafragmática posterior derecha con contenido adiposo.
Impresión: Enfisema asociado a enfermedad pulmonar difusa fibrosante, con patrón consistente con UIP, con leve progresión. Ateromatosis cálcica aortocoronaria.